TC de tórax

Descripción de hallazgos:
Vía aérea principal permeable. No se observa focos de condensación. Nódulo de 4 mm periférico en el lóbulo inferior derecho (imagen 93). Opacidad nodular alargada de 5 mm periférica del segmento basal anteromedial del lóbulo inferior izquierdo (imagen 111). Pequeño nódulo de 3 mm subpleural en el segmento superior del lóbulo inferior izquierdo (imagen 69). Pequeño nódulo calcificado de 2 mm en el segmento basal anterior del lóbulo inferior derecho, benigno. No se observa derrame pleural. Grandes vasos mediastínicos permeables y de calibre normal. Corazón de tamaño normal. Linfonodos mediastínicos de tamaño normal. No se observa adenopatías axilares ni hiliares. No se visualiza la glándula tiroides. Aumento de densidad del tejido adiposo cervical inferior, posiblemente en contexto de cambios post quirúrgicos. Esqueleto torácico sin lesiones destructivas.

Impresión:
Pequeños nódulos pulmonares bilaterales de naturaleza indeterminada.